Informe de TC de tórax

Antecedentes:
Disnea.

Hallazgos:
Árbol traqueobronquial principal permeable. No se identifican imágenes de condensación ni nódulos sólidos mayores de 4 mm. Pequeña opacidad nodular en vidrio esmerilado de 6 mm en el segmento superior del lóbulo inferior izquierdo, inespecífica. Corazón de tamaño normal. Pericardio fino, sin derrame. Superficies pleurales sin alteraciones. Grandes vasos mediastínicos de calibre y trayecto conservado, sin calcidicaciones parietales significativas. Linfonodos mediastínicos menores de 10 mm. Esqueleto torácico sin lesiones agresivas evidentes. Leves cambios degenerativos en columna dorsal. Lesión esclerótica con densidad mayor a 1000 UH en lámina derecha de T12, que puede corresponder a un foco de enostosis. En segmentos visibles del abdomen se identifican calcificaciones puntiformes en sistema excretor renal bilateral, compatibles con nefrolitiasis.

Impresión:
Examen torácico sin hallazgos patológicos significativos. Nódulo en vidrio esmerilado izquierdo, inespecífico. Nefrolitiasis puntiforme bilateral.